Hallazgos: Vía aérea principal permeable. No se observa focos de condensación. Persisten los dos pequeños nódulos de 3 mm en el segmento lateral del lóbulo medio y basal lateral del lóbulo inferior izquierdo (imágenes 75 y 110), sin variaciones significativas de tamaño. No han aparecido nuevos nódulos. No se observa derrame pleural. Grandes vasos mediastínicos permeables. Corazón de tamaño normal. Linfonodos mediastínicos normales. No se observa adenopatías axilares. Reservorio subcutáneo o pectoral izquierdo con catéter con extremo distal en vena braquiocefálica izquierda. Esqueleto torácico sin lesiones destructivas.
Impresión: Pequeños nódulos pulmonares bilaterales estables en tamaño.